Informe de TC de tórax
Hallazgos: Árbol traqueo-bronquial principal permeable. No se observa imágenes de condensación ni nódulos pulmonares sospechosos. Bandas atelectásicas basales bilaterales y en la língula. Superficies pleurales sin alteraciones .Leve cantidad de líquido pericárdico. Corazón de tamaño normal. Grandes vasos mediastínicos de trayecto y calibre normales. Tronco de la arteria pulmonar de 30 mm. Escasas placas cálcicas en cayado y aorta descendente. No se observan linfonodos mediastínicos ni axilares aumentados de tamaño. Múltiples lesiones óseas líticas del esqueleto torácico y fracturas por aplastamiento en cuerpos vertebrales dorsales descritas en exámenes previos, sin variación significativa. Fracturas en arcos costales anteriores segundo y cuarto izquierdos con signos de consolidación, sin cambios. Nódulos mamarios izquierdos calcificados, sin variación significativa. Resto del estudio sin cambios.
Impresión diagnóstica: Finas atelectasias subsegmentarias basales bilaterales y en língula.. Ateromatosis aórtica.